TC de tórax

Hallazgos:
Masa pulmonar central en lóbulo superior derecho de 62 mm de diámetro mayor, hipodensa con calcificaciones puntiformes, que ocluye las ramas bronquiales y arteriales de los segmentos anterior y apical del LSD, se extiende al mediastino donde contacta vena cava superior y carina. Marginada por engrosamiento septal y nódulos centrolobulillares. Enfisema leve paraseptal y centrolobulillar en vertices pulmonares. Grandes vasos mediastínicos de trayecto y calibre normal, con calcificaciones en arco aortico. No se observa derrame pleural, ni pericardico. Adenopatias paratraqueales derechas, prevasculares bilaterales, la mayor presenta calcificacion central y comprime el tronco venoso izquierdo. Adenopatias subcarinales. Corazón de tamaño normal.

Impresión diagnóstica:
Masa pulmonar de aspecto neoplásico en lóbulo superior derecho, con extensión a mediastino, compromiso nodal ipsi y contralateral.